HALLAZGOS:
Dilatación de la raiz aórtica. Aorta ascendente y descendente de calibre conservado. Medidas de la aorta: Segmento Medida (mm) Anillo valvular aórtico 34 x 33 Porción sinusal 53 Unión sino-tubular 42 Aorta ascendente proximal 29 Aorta ascendente distal 26 x 24 Arco aórtico transverso 21 x 22 Istmo 20 x 20 Aorta descendente 22 x 23 Aorta infradiafragmática 19 x 17 Aorta a la altura del tronco celíaco 18 x 17 Aorta a la altura de la arteria mesentérica superior 17 x 17 Aorta a la altura de las arterias renales 15 x 16 Aorta infrarrenal 15 x 14 Válvula aórtica tricúspide, de velos finos no calcificados de movilidad normal. Tronco de la arteria pulmonar de 26 mm de diámetro. Corazón de tamaño normal. La válvula mitral presenta moderado engrosamiento de los velos, y signos de prolapso. Linfonodos mediastínicos de tamaño normal. Superficies pleurales y pericardio sin alteraciones. Árbol traqueo-bronquial principal permeable. No se observa imágenes de condensación ni nódulos. Severa escoliosis, con elementos de osteosíntesis. Pequeño nódulo tiroideo derecho, de 8 mm. Elementos de sutura metálica en esófago distal.

IMPRESIÓN:
Severa ectasia anulo aórtica, con diámetro de 53 mm en la porción sinusal. Nódulo tiroideo derecho. Cambios mixomatosos y prolapso de la válvula mitral.